TC DE TÓRAX
HALLAZGOS: Se logra adecuado contraste a nivel de arteria pulmonar y ramas segmentarias. No se observan defectos de llene sugerentes de trombos. Arteria pulmonar a nivel de la bifurcación de calibre normal, mide 26 mm a nivel del tronco. Grandes vasos mediastínicos de trayecto normal. Placas de ateroma en aorta y vasos supraaórticos, con algunas calcificaciones. En el origen de la arteria subclavia izquierda producen una estenosis mayor al 50%. Cámaras cardiacas de tamaño normal, sin desviación de septo y con relación VD/VI menor a 1. Árbol tráqueo-bronquial principal permeable. Algunos bronquios segmentarios de pared engrosada, de predominio central. El bronquio del lóbulo superior derecho se aprecia estenótico. El lumen del bronquio del segmento apical del lóbulo superior derecho se encuentra obstruido. Pulmones sin imágenes de condensación ni nódulos mayores de 3 mm. Atelectasias subsegmentarias en lóbulos superior derecho y medio. No se observa derrame pleural. Linfonodo paratraqueal inferior derecha de 11 mm. Algunos linfonodos mediastínicos calcificados.
IMPRESIÓN DIAGNÓSTICA: Examen sin evidencia de tromboembolismo pulmonar. Engrosamiento de las paredes bronquiales de predominio central puede estar en contexto de enfermedad de la vía aérea. Estenosis del bronquio para el lóbulo superior derecho por engrosamiento de la pared, de naturaleza indeerminada. Ocupación del lumen del bronquio para el segmento apical del lóbulo superior derecho, podría corresponder a un tapón de mucus, se sugiere controlar. Ateromatosis aórtica y de vasos supraaórticos. Estenosis del origen de la arteria subclavia izquierda mayor del 50%.